Hallazgos:
Árbol tráqueo-bronquial principal permeable. Engrosamiento de paredes bronquiales, de predominio en segmentos basales de los lóbulos inferiores. Pequeño foco de condensación periférico basal posterior derecho y bandas atelectásicas bibasales. Bandas atelectásicas subsegmentarias en segmento inferior de la língula. Mínimo enfisema pulmonar paraseptal en lóbulos superiores. Áreas de parénquima pulmonar de menor densidad, con menor número de estructuras vasculares en língula, lóbulo inferior izquierdo y, en menor medida, en lóbulo inferior derecho y lóbulo medio. Tenues opacidades en vidrio esmerilado centrales en lóbulos superiores. No se observa nódulos pulmonares sospechosos. Derrame pleural laminar derecho. No se observa linfonodos mediastínicos aumentados de tamaño. Tronco de la arteria pulmonar mide 32 mm. Aorta ascendente aumentada de calibre hasta 42 mm, con placas ateromatosas calcificadas aorto-coronarias y de vasos supraaórticos. Aumento de tamaño de la aurícula izquierda. Leve cantidad de líquido pericárdico.

Impresión:
Pequeño foco de condensación basal derecho. Signos sugerentes de enfermedad de la vía aérea y bronquiolitis constrictiva. Dilatación de aorta ascendente. Aumento de calibre del tronco de la arteria pulmonar. Cardiomegalia leve y leve derrame pericárdico. Mínimo enfisema pulmonar. Ateromatosis aorto coronaria y de troncos supraaórticos.